TC de tórax
Hallazgos: Árbol traqueo-bronquial principal permeable. Persisten las áreas con patrón en mosaico de perfusión en língula, segmento apicoposterior del LSI y superior del lóbulo inferior izquierdo, sin cambios significativos, asociadas a leve engrosamiento bronquial y bronquiectasias cilíndricas. No se observan imágenes de condensación ni nódulos. Quiste aéreo de 8 mm en la periferia del segmento basal lateral del LID. Superficies pleurales y pericardio sin alteraciones. Corazón de tamaño normal. Grandes vasos mediastínicos de trayecto y calibre normales. Algunas placas de ateroma calcificadas aórticas. No se observan linfonodos mediastínicos aumentados de tamaño. Cambios degenerativos de columna dorsal. Fracturas antiguas de arcos posteriores de costillas 7º y 8º derechas. No se observan lesiones óseas agresivas.
Impresión: Examen sin evidencias de diseminación intratoráxica de su patología de base. Signos sugerentes de enfermedad de la vía aérea, sin cambios. Ateromatosis aórtica.